TC de tórax
Descripción de hallazgos: Pulmones hipoinsuflados. Ambos presentan aumento de grosor del intersticio axial y periférico en prácticamente todos los lóbulos. Se suma a esto imágenes de aumento de grosor del intersticio periférico. Pequeña condensación lobulillar periférica en el segmento medial del lóbulo medio. Adenopatía subcarinal. El árbol tráqueo bronquial principal se observa permeable, de tamaño dentro de rangos normales. Numerosas lesiones nodulares blásticas en esqueleto visible.
Impresión: Enfermedad pulmonar intersticial bilateral. Sus características son compatibles con linfangitis carcinomatosa. Lesiones osteoblasticas compatibles con metástasis.